DESCRIPCIÓN DE HALLAZGOS:
Tráquea y bronquios permeables y de calibre normal. Leve a moderado derrame pleural bilateral asociado a condensación y disminución de volumen en ambos lóbulos inferiores, mayor a izquierda. No se observan nódulos pulmonares. Grandes vasos de configuración y calibre conservado. Corazón de tamaño normal. Linfonodos mediastínicos sin alteración. Sonda enteral avanzada hacia el abdomen. Tubo traqueal bien situado. Líquido libre intraabdominal.

IMPRESIÓN DIAGNÓSTICA:
Derrame pleural bilateral. Condensación en ambos lóbulos inferiores mayor a izquierda.